Informe de TC de tórax
Hallazgos: Árbol traqueo-bronquial principal permeable. Densidad nodulares centrolobulillares en lóbulo superior derecho, sin variaciones significativas. No se observan imágenes de condensación. Bandas atelectásicas en ambos lóbulos inferiores. Lesiones espiculadas de aspecto secuelar en lóbulo superior derecho, de leve mayor tamaño. Nódulo sólido de 2 mm en el segmento apicoposterior del lóbulo superior izquierdo (imagen 92), de menor tamaño. Nódulo del segmento posterior del lóbulo superior (imagen 90), de 5 mm, sin variaciones. Trazas de enfisema centrolobulillar y paraseptal. No se identifica derrame pleural ni pericárdico Grandes vasos mediastínicos de trayecto y calibre normales. Corazón de tamaño normal. Adenopatía hiliar derecha de 10 mm, sin cambios No se observa lesiones traumáticas ni infiltrativas en esqueleto torácico. Espondilosis en columna dorsal.
Impresión: Signos inflamatorios de la vía aérea pequeña en el lóbulo superior derecho, sin cambios significativos Bandas atelectásicas en lóbulos inferiores. Lesiones secuelares en lóbulo superior derecho, de discreto mayor tamaño. Menor tamaño del nódulo en lóbulo superior izquierdo y estabilidad del nódulo en lóbulo superior derecho Adenopatía hiliar derecha, sin cambios. Enfisema pulmonar leve.